Informe de TC de tórax

Descripción de hallazgos:
Árbol traqueobronquial permeable. No se observan focos de condensación ni nódulos sospechosos. Pequeño nódulo calcificado de 3 mm en segmento apicoposterior, benigno. Superficies pleurales y pericardio sin alteraciones significativas. Grandes vasos mediastinicos de trayecto y calibre normal. Corazón de tamaño normal. No se observan linfonodos mediastínicos aumentados de tamaño. Esqueleto torácico sin lesiones infiltrativas o destructivas evidentes.

Impresión:
Estudio torácico sin evidencia de neumonía multifocal.